TC de tórax
Hallazgos: Árbol traqueo-bronquial principal permeable, con algunas secreciones mucosas en su interior. Tercio superior de la tráquea de mayor diámetro que lo habitual, mide hasta 32 mm. Bronquios principales derecho e izquierdo de 21 mm y 20 mm de diámetro, respectivamente. No se observan focos de condensación ni nódulos sospechosos. Presencia de algunos septos engrosados, con focos de retículo y algunas bronquiolectasias por tracción en la región subpleural del lóbulo superior y segmento superior del lóbulo inferior derechos. No se observa panalización. Superficies pleurales y pericardio sin alteraciones. Corazón de tamaño normal. Grandes vasos mediastínicos de trayecto y calibre normales. No se observan linfonodos mediastínicos aumentados de tamaño. Esqueleto torácico con lesiones degenerativas multisegmentarias. Sin evidencia de lesiones neoplásicas o traumáticas.
Impresión: Opacidades subpleurales superiores que pueden corresponder a imágenes residuales o eventualmente una enfermedad intersticial inicial. Dilatación de la tráquea como hallazgo incidental.